Descripción de hallazgos:
Árbol traqueo-bronquial principal permeable. Leve ascenso del hemidiafragma derecho. Pulmones sin imágenes de condensación. Bandas atelectásicas basales derechas. Nódulos sólidos pulmonares bilaterales. - A derecha: 5 mm en el segmento lateral del LM (imagen 83) y un segundo en el mismo segmento de 5 mm (Imagen 73), 7 mm en segmento anterior del LSD (Imagen 66), 4 mm en segmento superior del LID, 4 mm segmento lateral del lóbulo medio (imagen 79) - A izquierda: 4 mm en segmento apicoposterior del LSI (imagen 38) y 5 mm en el segmento basal posterior del LII (Imagen 78). Bronquiectasias cilíndricas en el lóbulo medio, con algunos broncolitos en su interior y disminución de volumen de dicho lóbulo. Superficies pleurales y pericardio sin alteraciones. Placas ateromatosas parcialmente calcificadas de aorta torácica y vasos supraaórticos. Corazón de tamaño normal. Discretas calcificaciones en la válvula aórtica. Grandes vasos mediastínicos de trayecto y calibre normales. No se observa linfonodos mediastínicos aumentados de tamaño. Linfonodos calcificados del hilio pulmonar derecho. Esqueleto torácico sin lesiones traumáticas ni infiltrativas evidentes. Sobredistensión vesicular que pudiera estar en contexto de ayuno. Lesión focal hipodensa de aspecto quístico del lóbulo hepático izquierdo, de 27 mm. Calcificación puntiforme suprarrenal derecha.

Impresión:
Pequeños nódulos pulmonares bilaterales de naturaleza indeterminada. Bronquiectasias y leve atelectasia del lóbulo medio, de aspecto secuelar. Ateromatosis aórtica y de vasos supraaórticos.